INFORME DE TC DE TÓRAX

HALLAZGOS:
Examen técnicamente adecuado, con buena opacificación de la arteria pulmonar y sus ramas. No se observan defectos de llene en el árbol arterial pulmonar compatibles con trombos. Tronco de la arteria pulmonar aumentado de calibre, mide de 34 mm de diámetro a nivel de la bifurcación. Aorta torácica de calibre normal, permeable. Severa cardiomegalia a expensas de cavidades izquierdas. Linfonodos mediastínicos e hiliares calcificados. Leve derrame pleural bilateral. Árbol traqueo-bronquial principal permeable. Enfisema paraseptal y centrolobulillar de predominio en lóbulos superiores. Áreas parcheadas periféricas con densidad en vidrio esmerilado predominantemente en LSD asociadas a engrosamiento septal bilateral . Pequeña área de condensación periférica en segmento posterior de LSD, de aspecto nodular y bordes mal definidos, mide alrededor de 2.5cm. Nódulo periférico de 7 mm en basal lateral de LII. Tiroides aumentada de tamaño, con realce heterogéneo. Incidentalmente se observan granulomas calcificados esplénicos y hepáticos.

IMPRESIÓN DIAGNÓSTICA:
Examen sin evidencias de tromboembolismo pulmonar. Severa cardiomegalia a expensas de cavidades izquierdas Tronco de arteria pulmonar aumentado de calibre, lo que puede estar en el contexto de hipertensión pulmonar. Leve derrame pleural bilateral. Enfisema paraseptal y centrolobulillar. Pequeña condensación en lóbulo superior derecho, de aspecto nodular, se sugiere controlar. Áreas parcheada con densidad en vidrio esmerilado y engrosamiento septal compatibles con congestión pulmonar. Nódulo en LII de naturaleza indeterminada. Bocio difuso.